TC de tórax

Hallazgos:
Vía aérea principal permeable. Ascenso del hemidiafragma derecho. Atelectasia parcial del lóbulo medio y del lóbulo inferior derecho. Bandas atelectásicas en la língula. Leve derrame pleural derecho. No se observa neumotórax. Aumento de calibre de la aorta ascendente hasta 40 mm. Placas de ateroma calcificadas parietales aórticas. Tronco de la arteria pulmonar de calibre normal. Corazón de tamaño conservado. Prótesis valvular mitral. Linfonodos mediastínicos de tamaño normal. Esternotomía con alambres de cerclaje continuos.

Impresión diagnóstica:
Atelectasia parcial del lóbulo medio y del lóbulo inferior derecho. Leve derrame pleural derecho. Ateromatosis cálcica aórtica y leve dilatación de aorta ascendente.